Informe de TC de tórax

Hallazgos:
El tronco de la arteria pulmonar y sus ramas se opacifican adecuadamente tras la administración de medio de contraste. Se identifica defectos de llenado endoluminales en ambas arterias para los lóbulos inferiores, de menor tamaño que en examen de enero de 2010. Los defectos de llenado en arterias interlobares y ramas segmentarias de los lóbulos superiores ya no son visibles en este examen. No se ve nuevos trombos. La relación ventrículo derecho - izquierdo es cercana a 1. El tronco de la arteria pulmonar mide 23 mm de diámetro. Aorta y grandes vasos permeables. No se identifica linfonodos mediastínicos mayores de 10 mm de diámetro. Corazón de tamaño conservado. No se identifica derrame pericárdico. En ambas bases pulmonares se identifica condensaciones de base pleural compatibles con infartos, de mayor tamaño que en examen previo. Además se identifica otra pequeña área de infarto en segmento inferior de la língula no visible en examen previo. No se observa derrame pleural.

Impresión:
Control de TEP reciente en ambas arterias para los lóbulos inferiores, sin evidencia de nuevos trombos. Áreas de infarto pulmonar en ambas bases pulmonares y segmento inferior de la língula.